TC de tórax

Hallazgos:
Ocupación del espacio aéreo de prácticamente todo el pulmón derecho de aspecto heterogéneo con el uso de contraste endovenoso, la cual se extiende hacia el mediastino con la presencia de extensas adenopatías subcarinal y paratraqueales que tienden a formar conglomerados y se confunden con la condensación previamente descrita. Las adenopatías paratraqueales superiores se observan mejor definidas, miden hasta 37 mm de diámetro y desvían la tráquea al lado izquierdo. Las estructuras hiliares derechas han perdido su definición y la arteria pulmonar se observa disminuida de calibre en la región hiliar. No se observan los bronquios para el lóbulo superior derecho ni el lóbulo medio y el bronquio para el lóbulo inferior derecho está disminuido de calibre. Disminución significativa de calibre de la vena cava superior. Adenopatías cervicales inferiores derechas. Adenopatías hiliares izquierdas. Adenopatías periesofágicas. Enfisema centrolobulillar en el pulmón izquierdo. No se observan nódulos. Corazón de tamaño normal. Derrame pleural derecho moderado. Nódulo suprarrenal izquierdo de 22 mm de diámetro. Adenopatías a la altura de la arteria renal izquierda de hasta 10 mm.

Impresión diagnóstica:
· Extensa neoplasia pulmonar derecha con signos de invasión del mediastino. · Extensas adenopatías hiliares y mediastínicas. · Significativa disminución de calibre de la vena cava superior. · Enfisema pulmonar. · Moderado derrame pleural derecho. · Nódulo suprarrenal izquierdo de aspecto neoplásico.